TC DE TÓRAX
DESCRIPCIÓN DE HALLAZGOS: Árbol traqueo-bronquial principal permeable. Pequeño traqueocele superior, posterolateral derecho. No se observa imágenes de condensación ni nódulos mayores de 4 mm. Corazón de tamaño normal. Aorta y arteria pulmonar de calibre normal. Nodulo mediastínico anterior de 26 mm de diámetro, de densidad líquida, de bordes bien definidos. No se observa adenopatías mediastínicas.
IMPRESIÓN: Quiste mediastínico anterior, posiblemente de origen tímico.